HALLAZGOS: Arteria pulmonar levemente aumentada de calibre, mide 31mm a nivel del tronco. Se observan defectos de llene hipodensos centrales en la arteria para el lóbulo superior derecho y para el segmento posterior del lóbulo superior izquierdo, ambas arterias interlobares comprometiendo lóbulo medio y língula, y todos los segmentos de los lóbulos inferiores. Corazón de tamaño normal, con relación VD/VI mayor de 1. Aorta permeable de calibre normal. No se observan adenopatías mediastínicas. Opacidades parenquimatosas periféricas de relleno alveolar y vidrio esmerilado en lóbulo superior derecho e inferior izquierdo, posiblemente en el contexto de infarto o hemorragia secundario a tromboembolismo pulmonar. En el lóbulo superior derecho se observa una opacidad retráctil con broquiectasias por tracción, de aspecto secuelar. No se observa derrame pleural ni neumotorax Desarrollo de circulacion colateral en pared toracica posterior y superior. Fusión de los arcos costales cuarto y quinto derechos.
IMPRESIÓN: Tromboembolismo pulmonar agudo con compromiso multisegmentario bilateral asociado a signos de hipertension pulmonar y sobrecarga de ventriculo derecho. Opacidades parenquimatosas posiblemente en el contexto de hemorragia o infarto pulmonar. Opacidad de aspecto secuelar con bronquiectasias por tracción en lóbulo superior derecho.